Tomografía computada de tórax

Hallazgos:
Artefactos de movimiento respiratorio y de adquisición en espiración. Árbol traqueo-bronquial principal permeable. Masa mediastínica y conglomerado de adenopatías mediastínicas, hiliares y supraclaviculares descritas en estudios previos, sin cambios significativos. Engrosamiento intersticial axial y periférico y numerosos nódulos bilaterales de leve menor cantidad. Corazón de tamaño normal. Grandes vasos mediastínicos de trayecto y calibre normales. Contenido hipodenso en el lumen de la vena yugular interna izquierda. En este estudio no se observa derrame pleural Disminución de opacidades parchadas en vidrio esmerilado en la língula y atelectasias basales subsegmentarias. Persiste foco de condensación en lóbulo superior derecho, sin cambios significativos. Esqueleto torácico sin lesiones traumáticas ni infiltrativas evidentes.

Impresión:
Desaparición del derrame pleural descrito en estudios previos. Leve menor cantidad del engrosamiento intersticial y de los nódulos bilaterales. Disminución de opacidades parchadas en vidrio esmerilado en la língula y persistencia del foco de condensación en lóbulo superior derecho. Trombosis de la vena yugular interna izquierda. Resto del examen sin cambios significativos.